Tomografía computada de tórax
Hallazgos: Árbol traqueo-bronquial principal permeable. Pulmones adecuadamente insuflados, sin imágenes de condensación ni nódulos sospechosos. Finas opacidades reticulares subpleurales bibasales y en el LID adyacente a osteofitos de la columna dorsal. Trazas de enfisema paraseptal. Atelectasia subsegmentaria basal derecha. No se observa derrame pleural ni neumotórax. Corazón de tamaño normal, con relación VD/VI < 1. Tronco de la arteria pulmonar de 25 mm de diámetro. Grandes vasos mediastínicos de calibre normales. La arteria carótida común izquierda se origina del tronco braquiocefálico, como variante de la normalidad. Placas de ateroma parcialmente calcificado de la aorta descendente y en el origen de la arteria subclavia izquierda. No se observan linfonodos mediastínicos aumentados de tamaño. Leve cambios degenerativos de la columna dorsal. Esqueleto torácico sin lesiones de aspecto agresivo.
Impresión: Examen sin evidencia de diseminación en el tórax de primario conocido. Trazas de enfisema paraseptal. Ateromatosis cálcica de la aorta descendente y en el origen de la arteria subclavia izquierda. Leve espondilosis dorsal.